Informe de TC de tórax
Hallazgos: Tráquea y bronquios fuentes permeables. Ocupación por secreciones en bronquios segmentarios para lóbulo inferior derecho. Extenso foco de condensación que compromete todo el lóbulo inferior derecho, con área hipodensa con burbujas aéreas en su espesor en el segmento basal posterior, que mide aproximadamente 57 x 51 mm. Otro pequeño foco de condensación se delimita en el segmento posterior del lóbulo superior derecho. Atelectasias subsegmentarias en lóbulos superiores, lóbulo medio y língula. Moderada cantidad de derrame pleural derecho con bordes convexos, reflejando signos de organización. Pequeños nódulos centrolobulillares en el lóbulo superior derecho. No se observan nódulos sospechosos. Corazón de tamaño normal. No se observa derrame pericárdico. Grandes vasos mediastínicos de trayecto calibre normales. Placas de ateroma calcificadas en aorta y troncos supraaórticos. Calcificaciones en arterias coronarias. Adenopatías paratraqueales inferiores de hasta 11 mm, subaórtica de 10 mm, subcarinales de hasta 17 mm, hiliares derechas de hasta 13 mm, hiliares izquierdas de 9 mm. También se observan otra adenopatía paracardíaca derecha de 12 mm y mamaria interna derecha de 7 mm. Tiroides de tamaño normal. Nódulos tiroideos bilaterales, el mayor a izquierda de 8 mm. Signos de daño hepático crónico. Adenopatías en ligamento gastrohepático hasta 12 mm, en el hilio hepático de hasta 11 mm e intercavo-aórticas hasta 10 mm. Dilatación de la vía biliar extrahepática, mide hasta 12 mm del colédoco suprapancreático. Nódulos peritoneales subhepáticos de hasta 12 mm. Bazo aumentado de tamaño, mide 12,6 cm. Nódulo mamario izquierdo con calcificación en su espesor de 13 mm. No se observa lesiones óseas destructivas.
Impresión: Extenso foco de condensación en lóbulo inferior derecho con imagen de absceso en formación en su espesor, asociado a moderado derrame pleural con algunos signos sugerentes de organización y adenopatías mediastínicas e hiliares. Signos de daño hepático crónico asociado a esplenomegalia leve. Adenopatías paracardíaca, en el ligamento gastrohepático, intercavo-aórticas, del hilio hepático y nódulos peritoneales subhepáticos aislados en las porciones visibles del abdomen, ¿implantes secundarios?, correlacionar con antecedentes. Ateromatosis aorto-coronaria y de troncos supraaórticos. Nódulos tiroideos bilaterales. Nódulo mamario izquierdo.